Informe de TC de tórax
Hallazgos: Adecuado contraste de la arteria pulmonar y sus ramas. Defectos de llene hipodensos y dilatación en la arteria pulmonar derecha distal, en las ramas segmentarias apical y posterior del lóbulo superior derecho, en la rama para el lóbulo medio y en las ramas para los segmentos superior, basales posterior y lateral del lóbulo inferior derecho compatible con trombos, así como en los segmentos basales del lóbulo inferior izquierdo. Tronco arterial pulmonar de calibre normal. Corazón levemente aumentado de tamaño, por relación VD/VI mayor a 1, no se observa derrame pericárdico. Calcificaciones en arterias coronarias. Aorta torácica de calibre normal, con placas de ateroma parcialmente calcificadas parietales, así como en el origen de la arteria subclavia izquierda. No se observaron adenopatías. Líquido pleural laminar derecho. Ascenso de la cúpula frénica derecha. Vía aérea principal permeable, con secreciones en el lumen de la tráquea. Atelectasia del segmento basal posterior del lóbulo inferior derecho, atelectasias subsegmentarias en lóbulos inferiores. Foco de condensación periférico triangular de base pleural y densidad heterogénea que compromete el segmento lateral del lóbulo medio. No se observa lesiones óseas de carácter destructivo.
Impresión: Tromboembolismo pulmonar bilateral lobar y segmentario, con leve dilatación de cámaras cardíacas derechas, lo que puede traducir algún grado de sobrecarga. Foco de condensación del lóbulo medio compatible con infarto - hemorragia pulmonar. Atelectasias bibasales. Ateromatosis aortocoronaria. Derrame pleural laminar derecho.